Hallazgos: Vía aérea principal permeable. Atelectasias parciales de aspecto crónico del segmento anterior de lóbulo superior izquierdo y de la língula, asociadas a bronquiectasias cilíndricas y varicosas, con ascenso del hemidiafragma izquierdo e hiperinsuflación compensatoria del segmento apicoposterior, determinando un desplazamiento del mediastino hacia contralateral. Patrón en mosaico con disminución de estructuras vasculares en las áreas hipodensas. Tenues opacidades en vidrio esmerilado en la periferia del lóbulo inferior derecho. Leve enfisema centroacinar. Superficies pleurales sin alteraciones. Corazón de tamaño normal. Calcificaciones coronarias y del plano valvular aórtico y mitral. pericardio fino dilatación de la descendente hasta 39 mm. Tronco la arteria pulmonar mide 29 mm. Placas de ateroma cálcicas parietales aórticas y de vasos supraaórticos. No se observan linfonodos aumentados de tamaño. Engrosamiento difuso de la glándula suprarrenal izquierda. Leve dilatación de la vía biliar extrahepática, mide 10 mm en el hepático común. Divertículos de colon no complicados. Pequeña hernia de Bochdalek izquierda, no complicada. Nódulo mamario derecho de 14 mm. Cambios degenerativos multisegmentarios de la columna dorsal fractura por insuficiencia con marcada disminución de altura del cuerpo vertebral T6 y fusión parcial de este con el cuerpo vertebral T7. No se observa lesiones de aspecto agresivo.
Impresión: Signos de bronquiolitis constrictiva asociados a atelectasias crónicas con bronquiectasias del lóbulo superior izquierdo y de la língula, que determinan marcado ascenso del hemidiafragma ipsilateral con hiperinsuflación compensatoria del segmento apicoposterior y desplazamiento del mediastino a contralateral. Tenues opacidades en vidrio esmerilado en el lóbulo inferior derecho, de aspecto residual. Leve enfisema pulmonar. Dilatación de la descendente. Degeneración esclerótica valvular aórtica y mitral. Ateromatosis aortocoronaria y supraaórtica. Nódulo mamario derecho. Fractura por insuficiencia del cuerpo vertebral T6. Leve dilatación de la vía biliar extrahepática, sin causa evidente por este método. Signos sugerentes de hiperplasia suprarrenal izquierda.